TC de tórax

Descripción de hallazgos:
Tráquea y bronquios principales permeables. Han disminuido de tamaño los nódulos sólidos conocidos del segmento posterior del LSD (imagen 114) y del segmento lateral del lóbulo medio (imagen 168). El nódulo cavitado del LSI ya no es visible en el examen actual. Disminución de tamaño y densidad del nódulo del segmento basal posterior del LII, el que previamente medía 8 mm y actualmente mide 6 mm (imagen 217). Disminución de tamaño del nódulo pericisural izquierdo que previamente medía 16 mm (imagen 200) y que actualmente mide 12 mm (imagen 208). Cambios postquirúrgicos del LII. No se identifican focos de condensación. Superficies pleurales sin alteraciones, no se identifica derrame. Grandes vasos mediastinicos de calibre y trayecto conservado. Reservorio de quimioterapia en región pectoral derecha con catéter que ingresa a través de vena yugular interna y cuyo extremo distal se sitúa en vena cava superior, sin trombos ni alteraciones de su calibre. Corazón de tamaño normal. No se identifica derrame pericárdico. No hay presencia de adenopatías mediastínicas. Esqueleto torácico sin alteraciones.

Impresión diagnóstica:
Disminución de tamaño de los nódulos pulmonares bilaterales. El nódulo cavitado del LSI ya no es evidente en este examen.